TC de tórax

Hallazgos:
Artefacto de movimiento respiratorio, lo que limita la interpretación de la imagen. Árbol traqueo-bronquial principal permeable. Con algunas secreciones bronquiales. No se observa imágenes de condensación ni nódulos pulmonares sospechosos mayores de 6 mm. Superficies pleurales y pericardio sin alteraciones. Corazón de tamaño normal. Ateromatosis coronaria. Grandes vasos mediastínicos de trayecto y calibre normales. Placas ateromatosas calcificadas aórtica y de vasos supraaórticos. No se observan linfonodos mediastínicos aumentados de tamaño. Esqueleto torácico sin lesiones infiltrativas evidentes. Hígado de contornos nodulares, bordes romos y cisuras amplias con lesión focal hipodensa de hasta 26 mm.

Impresión:
Ateromatosis cálcica aorto-coronaria y de vasos supraaórticos. Signos de daño hepático crónico, con lesión focal hipodensa.